TC DE TÓRAX

HALLAZGOS:
Arteria pulmonar de calibre normal, de 24 mm de diámetro. No se observa defectos de llene del árbol arterial pulmonar sugerentes de tromboembolismo. Dilatación de las arterias bronquiales. Aorta torácica de trayecto y calibre normales, sin alteraciones evidentes. Signos de trombosis venosa crónica en el tronco venoso braquicefálico. Traquea y bronquios permeables, de calibre conservado. Banda cicatricial en el lóbulo superior derecho, con aspecto de secuela actínica. Progresión de la condensación y aumento de atenuación en vidrio esmerilado del lóbulo inferior izquierdo el que actualmente está casi completamente comprometido. Regresión casi completa del foco de densidad en vidrio esmerilado del lóbulo inferior derecho. Derrame pleural izquierdo leve, de mayor cuantía que en estudio previo. No se observan lesiones óseas destructivas. Cambios postquirúrgicos y prótesis mamaria derecha sin cambios.

IMPRESIÓN:
La evolución del compromiso del lóbulo inferior izquierdo es más sugerente de un cuadro infeccioso que de hemorragia alveolar, no asi, las opacidades del lóbulo inferior derecho cuya rápida desaparición es compatible con hemorragia.